TC de tórax

Antecedentes:
Trombosis vena mesentérica y portal. Sospecha de cáncer de colon sigmoides. Descartar implantes secundarios a nivel pulmonar.

Hallazgos:
Tráquea y bronquios principales permeables. No se identifican imágenes de condensación. Bandas parenquimatosas en segmentos posteriores de ambos lóbulos inferiores, de aspecto atelectásico. No se observan nódulos pulmonares sospechosos. Leve enfisema pulmonar paraseptal de predominio apical y mínimo centrolobulillar. No se observa derrame pleural. Pericardio fino. Grandes vasos mediastínicos de calibre normal. Escasas placas ateromatosas parcialmente calcificadas aórticas y en vasos supraaórticos. Corazón de tamaño normal. Calcificaciones en vasos coronarios izquierdos. No se identifican linfonodos mediastínicos ni hiliares mayores de 10 mm. Pequeño linfonodo paracardíaco derecho de 4 mm, inespecífico. Esqueleto torácico sin lesiones infiltrativas ni destructivas evidentes. Cambios degenerativo de la columna dorsal. Vía venosa epicutáneo derecha con extremo distal del catéter en vena cava superior.

Impresión:
Leve enfisema pulmonar. Ateromatosis aortocoronaria y de vasos supraaórticos.